TC DE TÓRAX

HALLAZGOS:
Árbol traqueobronquial principal permeable. Cambios postquirúrgicos en los tres lóbulos pulmonares derechos. Nódulo de 3 mm en segmento basal lateral del lóbulo inferior derecho y otro subpleural de 4 mm en el mismo segmento, sin cambios respecto a estudios previos (imagen 154 y 172, serie 1). Micronódulos de distribución centrolobulillar en segmento lingular inferior, algunos de ellos con morfología en ¨árbol en brote¨, no presentes en estudio previo. También han aparecido otras pequeñas densidades centroacinares en vidrio esmerilado en el lóbulo inferior izquierdo. No han aparecido otros nódulos. Líquido pleural laminar derecho, de aspecto residual postquirúrgico. No se identifica pericárdico. Corazón de tamaño normal. Grandes vasos mediastínicos de calibre conservado, permeables. Dilatación de arteria bronquial derecha. Placa de ateroma calcificada en origen de arteria subclavia izquierda. Linfonodos mediastínicos de tamaño normal. No se identifica lesiones de carácter infiltrativo en esqueleto torácico. Reservorio de quimioterapia sobre pectoral mayor derecho con catéter venoso que termina en vena cava superior. HALLAZGOS: Cambios postquirúrgicos en pulmón derecho. Micronódulos centrolobulillares en língula y lóbulo inferior izquierdo, posiblemente de origen inflamatorio. Dos pequeños nódulos pulmonares en el lóbulo inferior derecho, sin cambios.